Informe de TC de tórax

Hallazgos:
Vía aérea principal permeable. No se observa focos de condensación. Nódulo de 4 mm en el segmento anterior del lóbulo superior derecho (imagen 77). Nódulo sólido subpleural de 5 mm en el segmento superior del lóbulo inferior derecho (imagen 85). Dos nódulos de 2 mm en el segmento anterior del lóbulo inferior izquierdo (imagen 66 y 83). No se observa derrame ni engrosamientos pleurales. Corazón de tamaño normal. No hay derrame pericárdico. Grandes vasos del mediastino de calibre normal, permeables. Ateromatosis aórtica. No se observa adenopatías del mediastino. Espondilosis y discopatías degenerativas multisegmentarias. No se observa lesiones óseas destructivas. Aparente engrosamiento parietal asimétrico del cuerpo y fondo gástrico, concordante con diagnóstico de referencia. Quiste renal exofítico izquierdo de 19 mm.

Impresión:
Nódulos pulmonares bilaterales, de naturaleza indeterminada. Ateromatosis aórtica.